Informe de TC de tórax
Descripción de hallazgos: Persisten las numerosas opacidades focales nodulares en ambos pulmones de distribución marcadamente peribronquiolar, muchas de ellas con imágenes de broncograma en su espesor, algunos dilatados. Han aparecido varias lesiones nuevas en relación a control previo del 5 de enero del 2010, otras han aumentado de tamaño y otras permanecen estables. Se observa discreta dilatación cilíndrica de algunas estructuras bronquiales e impactación mucosa de una de ellas en ambos lóbulos superiores. No se observa imágenes de panal o áreas de atenuación en vidrio esmerilado. No se observa retículo intralobulillar. Pequeña formación quística de 9 mm. de diámetro en el segmento basal lateral del lóbulo inferior izquierdo. Suturas metálicas en el pulmón derecho en zonas de biopsia previa. No se observa derrame pleural. El árbol tráqueo bronquial principal se observa permeable. No se observa linfonodos mediastínicos aumentados de tamaño. Calcificaciones parietales aórticas. Cámaras cardíacas de tamaño normal.
Impresión: Enfermedad pulmonar nodular multifocal de distribución peribronquiolar. Entre las posibilidades diagnositicas considerar la posibilidad de un desorden linfoproliferativo, granulomatosis broncocentrica, COP. El patrón no es característico de UIP ni NSIP.